Informe de TC de tórax

Hallazgos:
Vía aérea principal permeable, con algunas secreciones en la tráquea y bronquio fuente derecho. Nódulos sólidos de 4 mm en los segmentos basal anterior y basal medial del lóbulo inferior derecho y posterior del lóbulo superior derecho. Mínimo engrosamiento septal liso los lóbulos superiores. Atelectasia parcial de los lóbulos inferiores. Moderado derrame pleural bilateral, sin signos de organización. Oclusión completa de la vena cava superior, justo previo a la desembocadura en la aurícula derecha, en un segmento de unos 15 mm de longitud aproximadamente. El drenaje venoso llega a través del sistema ácigos a la vena cava inferior y hay desarrollo de múltiples colaterales venosas en el mediastino y en la pared toracoabdominal. Venas yugulares internas y subclavias permeables. Aorta torácica de calibre normal, con placas de ateroma parietales parcialmente calcificadas. Corazón aumentado de tamaño en forma global, no se observa derrame pericárdico ni trombos intracavitarios. Linfonodos mediastínicos de tamaño normal. Linfonodos cervicales inferiores izquierdos levemente aumentados de tamaño hasta 17 mm. Alteración de la estructura ósea, posiblemente en contexto de nefropatía crónica.

Impresión diagnóstica:
Trombosis crónica de vena cava superior, según lo descrito. Moderado derrame pleural bilateral. Cardiomegalia. Pequeñas adenopatías cervicales inferiores izquierdas.